Informe de TC de tórax
Hallazgos: Tráquea y bronquios principales permeables. Bronquiectasis cilíndricas en lóbulo superior derecho y lóbulo medio sin cambios. No se observa imágenes de condensación. Nódulo sólido de 3 mm en língula ( imagen 80 ) y segmento basal, lateral del lóbulo inferior izquierdo (imagen 88) sin cambios respecto a estudio previo. No se observan nuevos nódulos. Banda atelectásica basal izquierda en lóbulo medio. No se observa derrame pleural. Corazón de tamaño normal. Pericardio sin alteraciones. Grandes vasos mediastínicos de trayecto y calibre conservado. Placa ateromatosa aórticas calcificadas. No se observan linfonodos mediastínicos aumentados de tamaño. No se observan lesiones óseas destructivas. Nódulo de Schmorl en cuerpo vertebral de T12.
Impresión: Control de Ca de colon con nódulos pulmonares de naturaleza indeterminada, estables en tamaño. Ateromatosis aórtica.